TOMOGRAFÍA COMPUTADA DE TÓRAX

HALLAZGOS:
Extenso foco de condensación con broncograma aéreo en el lóbulo superior derecho que compromete gran parte del segmento apical, segmento anterior y posterior. No se observan signos de necrosis o cavitación. También se observa pequeño foco de condensación peribronquial en el segmento superior del lóbulo inferior derecho. Bandas atelectásicas bilaterales. Leve derrame pleural derecho. Traquea y bronquios permeables, sin lesiones endoluminales. No se observan nódulos pulmonares. Grandes vasos de configuración y calibre conservado. Corazón de tamaño normal. No se observa linfonodos mediastínicos aumentados de tamaño. Linfonodo hiliar derecho aumentado de tamaño de 11 mm. de diámetro. Glándulas suprarrenales normales.

IMPRESIÓN DIAGNÓSTICA:
Hallazgo compatible con extensa neumonia del lóbulo superior derecho. Adenopatía hiliar derecha reactiva. Leve derrame pleural derecho.